Informe de TC de tórax

Hallazgos:
Insuflación pulmonar adecuada. Nódulo de 3 mm. de diámetro en el segmento lateral del lóbulo medio. Nódulo de 2 mm en el segmento apical del lobulo superior derecho. Escasas imágenes de enfisema paraseptal . Arbol traqueobronquial principal permeable. Placas de ateroma calcificadas en las paredes aórticas y vasos supraaórticos. Oclusión en el origen de la arteria subclavia izquierda con circulación a través de la vertebral de este mismo lado. No se observan linfonodos hiliares o mediastínicos aumentados de tamaño. Cámaras cardíacas de tamaño normal.

Impresión:
Pequeños nódulos pulmonares derechos de aspecto tomográfico indeterminado., estables en tamaño Enfisema pulmonar. Ateromatosis aórtica y de arterias coronarias. Oclusión de arteria subclavia izquierda.